Informe de TC de tórax
Hallazgos: Adecujada opacificación del tronco de la arteria pulmonar, que es de calibre normal (mide 22 mm de diámetro). No se observan defectos de llenado sugerentes de trombo en las ramas principales, lobares, segmentarias o subsegmentarias. Cavidades cardíacas de tamaño normal. No se observan adenopatías mediastínicas. Grandes vasos mediastínicos de trayecto y calibre conservado, permeables. Tráquea y vía aérea principal permeable, de calibre normal. Pulmones levemente hipoinsuflados, lo que limita su evaluacion. En los lobulos superiores impresiona existir un patron micronodular (antecedente de TBC miliar). No se observan focos de condeensación. No hay signos de derrame pleural o neumotórax. No se identifica derrame pericárdico.
Impresión diagnóstica: Examen sin evidencias de tromboembolismo pulmonar. Patron micronodular en los lobulos superiores ¿TBC?